Tomografía computada de tórax
Hallazgos: Árbol traqueo-bronquial principal permeable. Pulmones sin imágenes de condensación ni nódulos sospechosos. Opacidades en vidrio esmerilado asociadas a leve engrosamiento septal liso en los segmentos basal anterior de LID, lateral del lóbulo medio y língula. Atelectasias subsegmentarias basales posteriores. Escasos pequeños nódulos pulmonares bilaterales calcificados, benignos. No se identifica derrame pleural. Superficie pericárdica sin alteraciones. Corazón aumentado de tamaño a expensas principalmente de las aurículas. Grandes vasos mediastínicos de calibre y trayecto normales. Ateromatosis calcificada aortocoronaria y de troncos supraaórticos. Calcificaciones en el anillo valvular aórtico. No se observa linfonodos mediastínicos ni hiliares pulmonares aumentados de tamaño. Esqueleto torácico sin lesiones destructivas infiltrativas evidentes. Reservorio de quimioterapia pectoral derecho, con catéter con extremo distal en vena cava superior. Dispositivo marcapasos pectoral izquierdo, con electrodos en aurícula y ventrículo derechos.
Impresión: Atelectasias subsegmentarias bibasales y escasas densidades intersticiales inespecíficas. Cardiomegalia. Ateromatosis aortocoronaria y de troncos supraaórticos.